Tomografía computada de tórax

Hallazgos:
Tráquea y bronquios permeables de calibre conservado. No se observan focos de condensación ni nódulos sospechosos. Los focos en vidrio esmerilado respecto a examen del 23 de febrero del 2015 se han resuelto. No se demostró nuevas opacidades pulmonares. No se observa derrame pleural. Grandes vasos del mediastino de trayecto y calibre conservado. Corazón de tamaño normal. Pericardio sin alteraciones. Linfonodos cervicales inferiores el mayor de 10 mm. Linfonodos mediastínicos paratraqueal derecho, subcarinal, hiliar derecho y axilares. Que han disminuido de tamaño respecto a examen previo. Hernia hiatal por deslizamiento. No se observan lesiones óseas destructivas.

Impresión:
Resolución de opacidades pulmonares previamente descritas. Disminución de tamaño de adenopatías multicompartimentales. Hernia Hiatal.